TC DE TÓRAX

HALLAZGOS:
Árbol traqueo bronquial principal permeable. Han desaparecido las pequeñas opacidades nodulares agrupadas en el segmento superior del lóbulo inferior derecho. Parénquima pulmonar sin signos de condensación. Pequeño nódulo calcificado de 3 mm en el segmento basal lateral del lóbulo inferior derecho, benigno. Nódulo de 2 mm en el segmento medial del lóbulo medio, vista en examen previo, sin cambios. Discreto enfisema centrolobulillar hacia segmentos superiores en forma bilateral. Bandas atelectásicas subsegmentarias bibasales. No se observa derrame pleural. Superficies pleurales lisas. Corazón de tamaño normal. No se observa derrame pericárdico. Grandes vasos mediastínicos son de trayecto y calibre normal. Placas ateromatosas en arco aórtico, troncos supraaórticos y aorta descendente, sin cambios respecto a examen previo. No se observa linfonodos mediastínicos aumentados de tamaño. Alambres de esternotomía y clips mediastínicos, sin cambios. Esqueleto torácico sin evidencias de lesiones óseas, traumáticas o destructivas. Espondilosis de la columna dorsal.

IMPRESIÓN:
Examen sin evidencias de diseminación de tumor primario. Mínimo enfisema pulmonar. Ateromatosis aórtica y de troncos supraaórticos.